Tomografía computada de tórax

Antecedentes:
Obs disección aórtica. Dolor torácico.

Descripción de hallazgos:
Aorta torácica de trayecto y calibre conservado, sin evidencia de disección o hematoma aórtico. Troncos supraaórticos permeables de de calibre conservado. Tronco de arteria pulmonar de calibre conservado. Corazón de tamaño normal. Arterias coronarias sin alteraciones evidentes. No se observan adenopatías mediastínicas o hiliares. Ganglio mamario derecho y paracardíaco 21 no ha aumentado de tamaño. Tráquea y bronquios permeables, de calibre normal. No se observan focos de condensación. Nódulo con atenuación en vidrio esmerilado en el lóbulo inferior izquierdo 6 mm (imagen 242). No se observa derrame pleural. Estructura ósea sin lesiones destructivas o infiltrativas. Asimetría mamaria con áreas de mayor densidad lineales en el espesor de la mama derecha. Cambios quirúrgicos en la mama izquierda. Hígado de aspecto metastásico y líquido libre intraabdominal.

Impresión:
Examen sin hallazgos sugerentes de primera aórtica aguda. Adenopatía mamaria derecha y paracardíaca. Pequeño nódulo pulmonar izquierdo de naturaleza indeterminada.